Tomografía computada de tórax

Descripción de hallazgos:
Traquea y bronquios principales permeables. Grandes vasos mediastínicos de trayecto y calibre normal. Pequeñas densidades centrolobulillares en el vértice del segmento apical del LSD, algunas con configuración en arbol en brote. Nódulo sólido de 4 mm de diámetro en el segmento basal medial del LID, con pequeña calcificación excéntrica. No se observa derrame pleural. No se observa linfonodos mediastínicos aumentados de tamaño. Corazón de tamaño normal.

Impresión diagnóstica:
Pequeño nódulo sólido de naturaleza indeterminada en el lóbulo inferior derecho Densidades centrolobulillares en el vértice del LSD. Por su configuración en arbol en brote, pueden corresponder a un cuadro infeccioso. Se sugiere controlar.